TC DE TÓRAX
ANTECEDENTES CLÍNICOS: Ingestión de cáusticos en 2018, reconstrucción de tránsito con ascenso de colon, fiebre, descartar colección. No se cuenta con tomografías previas.
HALLAZGOS: Vía aérea principal permeable. No se observa focos de condensación. Tenue opacidad nodular en vidrio esmerilado peribroncovascular en el segmento anterior del lóbulo superior derecho, mide aproximadamente 17 mm. Derrame pleural laminar bilateral. No se observa neumotórax. Grandes vasos mediastínicos permeables y de calibre conservado. Catéter subclavio derecho con extremo distal en vena cava superior. Corazón de tamaño normal, leve cantidad líquido pericárdico. Cambios quirúrgicos de interposición enteral mediastínica anterior retroesternal, no se observa filtración de medio de contraste dado por vía oral ni colecciones líquidas delimitadas. Esófagostomía cervical lateral izquierda. Sonda enteral ingresando por la región cervical lateral izquierda, lateral a la glándula tiroides, con curso través del esófago, este último de paredes engrosadas en forma difusa, su extremo distal está en el tercio distal del esófago.
IMPRESIÓN: Opacidad nodular en vidrio esmerilado del lóbulo superior derecho, que puede ser origen inflamatorio. Derrame pleural laminar bilateral.